TC DE TÓRAX

DESCRIPCIÓN DE HALLAZGOS:
Árbol traqueo-bronquial principal permeable. No se observan focos de condensación ni nódulos sospechosos. Quiste aéreo aislado de 7mm en lóbulo superior derecho. No se identifica derrame pleural ni neumotórax. Pericardio sin alteraciones. Corazón de tamaño normal. Grandes vasos mediastínicos de trayecto y calibre normales. Leve ateromatosis aórtica. Adenopatía paraesofágica de 12 mm ( I:221). Resto de linfonodos mediastínicos de tamaño normal. No se identifican lesiones óseas traumáticas ni destructivas en el esqueleto torácico.

IMPRESIÓN:
Adenopatía paraesofágica baja, indeterminada. Estudio sin signos de diseminación torácica de primario conocido. Ateromatosis aórtica.